Tomografía computada de tórax

Descripción de hallazgos:
Examen técnicamente limitado por artefacto de movimiento. En estas condiciones: Árbol traqueo-bronquial principal permeable. Moderado derrame pleural derecho y leve a izquierda, con atelectasias pasivas asociadas. Engrosamiento septal liso bilateral como signos de edema intersticial pulmonar. No se identifican imágenes de condensación ni nódulos sospechosos. Corazón aumentado de tamaño. Prótesis valvular aórtica. Engrosamiento de hipodensidad en relación a la válvula aórtica, la cual es parcialmente evaluable con artefactos de movimiento. Plastia mitral. Dilatación de la vena cava inferior y reflujo a las venas hepáticas Aorta torácica de trayecto y calibre normal. Tronco de la arteria pulmonar mide 29 mm de diámetro. Leve ateromatosis calcica aortocoronaria y de troncos supraaórticos. Aumento de densidad rodeando la vena yugular interna izquierda, que puede corresponder a un sangramiento a este nivel. No se observa linfonodos mediastínicos aumentados de tamaño. Esqueleto torácico sin lesiones. Catéter central yugular derecho con extremo distal insinuado en aurícula derecha. Alambres de esternotomía bien alineados.

Impresión:
Signos de congestión pulmonar. Derrame pleural bilateral moderado derecha y leve a izquierda. Cardiomegalia. Prótesis valvular mitral y aórtica. Engrosamiento de la válvula aórtica Ateromatosis aorto-coronaria y de troncos supraaórticos.